TC de tórax
Hallazgos: Tubo endotraqueal bien situado. Línea venosa subclavia derecha avanzada hasta vena cava superior. Arteria pulmonar a nivel de la bifurcación, troncos supraaórticos y aorta toráxica, de calibre normal.Calcificaciones parietales de la aorta. Cámaras cardíaca de tamaño normal, sin desviación de septo y con relación VD/VI menor a 1. Árbol tráqueo-bronquial principal permeable. Pulmones bien insuflados. Atelectasias segmentarias bibasales. Múltiples nódulos bilaterales, poligonales, homogéneos; el mayor en segmento anterior del lóbulo superior izquierdo de 17mm.Un nódulo en el LM, con una pequeña cavitación. No se observa derrame pleural. Linfonodos mediastínicos aumentados en número, menores a 10 mm. No se evidencia extravasación de contraste.
Impresión diagnóstica: Nódulos pulmonares bilaterales de naturaleza indeterminada.